TC DE TÓRAX
HALLAZGOS: Catéter yugular izquierdo con su extremo tal en vena cava superior. Cánula endotraqueal posición adecuada. Sonda transesofágica avanzada hasta abdomen. Vía aérea central permeable. Extenso derrame pleural bilateral con condensación y atelectasia pasiva prácticamente global de ambos lóbulos inferiores y de los segmentos posteriores de lóbulos superiores. Opacidades parcheadas en vidrio esmerilado en el parénquima pulmonar restante , posiblemente de origen inflamatorio infeccioso. Grandes vasos mediastínicos de trayecto y calibre normales. Abundantes placas calcificadas en pared aórtica. Corazón aumentado de tamaño. Pericardio fino. Calcificaciones en arterias coronarias.